TC de tórax
Descripción de hallazgos: Adecuada representación de la arteria pulmonar y sus ramas, no identificando defectos de llene compatible con trombos. Tronco arterial pulmonar de calibre normal, mide 26 mm. Aorta ascendente dilatada, mide 43 mm de diámetro mayor. Restantes grandes vasos mediastínicos de calibre y trayecto conservados. Arterias bronquiales de calibre normal. Reservorio de quimioterapia en región pectoral derecha, con catéter con extremo distal en vena cava superior. Corazón de tamaño normal, sin signos de sobrecarga ventricular derecha. No se reconoce derrame pericárdico. Árbol traqueo-bronquial principal permeable. No se identifica imagen de condensación ni nódulos sospechosos. Tampoco derrame pleural. No se observa adenopatías mediastínicas. Esqueleto sin lesiones infiltrativas. Prótesis mamaria izquierda. Clips quirúrgicos en el lecho vesicular.
Impresión: Examen sin evidencia tromboembolismo pulmonar. Dilatación aneurismática de la aorta ascendente.